TC de tórax

Hallazgos:
Examen técnicamente adecuado, con buena opacificación de la arteria pulmonar y sus ramas. No son visibles defectos de llene sugerentes de trombos. Atelectasias parcial del lóbulo medio y ambos lóbulos inferiores. No se observa focos de condensación. Tronco de la arteria pulmonar de calibre normal, mide 23 mm de diámetro. Cámaras cardiacas de tamaño conservado, con relación VD/VI < 1. Aorta de calibre normal. No se observa linfonodos mediastínicos aumentados de tamaño. Tráquea y bronquios principales permeables. Esqueleto torácico sin lesiones infiltrativas ni traumáticas. Elementos de osteosíntesis humerales. Nódulo hipodenso tiroideo izquierdo de 10 mm.

Impresión diagnóstica:
Examen sin evidencias de tromboembolismo pulmonar. Atelectasias del lóbulo medio y lóbulos inferiores.